TOMOGRAFÍA COMPUTADA DE TÓRAX
HALLAZGOS: Árbol traqueo-bronquial principal permeable. Atelectasias bibasales subsegmentarias. Focos de condensación descritos en tomografía previa, de menor extensión. Ya no se identifican opacidades en vidrio esmerilado en el lóbulo superior derecho presentes en estudio previo. Derrame pleural laminar izquierda. No se observa derrame pericardico. Corazón de tamaño normal. Grandes vasos mediastínicos de trayecto normal. La vena braquiocefálica izquierda presenta una imagen hipodensa laminar irregular en su lumen. Se ha retirado la vía venosa subclavia izquierda. En este estudio no angiográfico, no se logra identificar defectos endoluminales sugerentes de trombos a nivel de las ramas centrales de la arteria pulmonar. No se observan linfonodos mediastínicos mayores de 10 mm de diámetro menor. Reservorio de quimioterapia a derecha, con extremo distal de su catéter en aurícula derecha.
IMPRESIÓN: Posible trombosis parcial de la vena braquiocefálica izquierda, otra posibilidad es artefacto de flujo venoso. Menor extensión de los focos de condensación bibasales descritos en estudio previo. Derrame pleural laminar izquierdo.